Hallazgos:
Vía aérea principal permeable. Tubo traqueal a 45 mm de la carina. Mayor engrosamiento de septos interlobulillares asociado a opacidades nodulares en vidrio esmerilado y focos de relleno alveolar, compatibles con mayor congestión pulmonar. Condensación - atelectasia de los segmentos superior y basales anterior, lateral y posterior del LID y del superior, basales lateral y posterior del LII. Derrame pleural bilateral, de mayor cuantía. Persiste hipodensidad central en rama arterial pulmonar para la língula sugerente de trombo y área focal hipodensa en el segmento superior del LID, sugerente de infarto. El tronco de la arteria pulmonar mide 31 mm, con relación VD/VI < 1. Persiste trombo de aspecto agudo en vena cava superior, tronco venoso braquiocefálico izquierdo y vena yugular interna izquierda. Resto de los vasos mediastínicos y corazón sin cambios. Persisten adenopatías mediastínicas, de leve mayor tamaño alcanzando hasta 11 mm Esqueleto torácico sin lesiones destructivas. Catéter venoso subclavio derecho con extremo distal en vena cava superior. Sonda enteral avanzada a estómago. Defecto de cobertura cutánea en epigastrio, con caracteres de laparotomía contenida.

Impresión:
Signos de edema pulmonar. Derrame pleural bilateral de mayor cuantía. Condensación - atelectasia casi completa de lóbulos inferiores. Tromboembolismo pulmonar segmentario, sin signos de sobrecarga ventricular derecha, sin cambios. Trombosis parcial de la vena cava superior, tronco venoso braquiocefálico izquierdo y vena yugular izquierda, sin cambios. Adenopatías mediastínicas de leve mayor tamaño.